Informe de TC de tórax

Hallazgos:
Examen técnicamente adecuado, con buena opacificación de la arteria pulmonar y sus ramas. No se observan defectos de llene en el árbol arterial pulmonar compatibles con trombos. Tronco de la arteria pulmonar de 33 mm de diámetro. Cámaras cardiacas de tamaño conservado, con relación VD/VI < 1. Grandes vasos mediastínicos sin alteraciones. Escasa ateromatosis aórtica. No se observan linfonodos mediastínicos aumentados de tamaño. Superficies pleurales y pericardio sin alteraciones. Árbol traqueo-bronquial principal permeable. Pulmones adecuadamente insuflados. Múltiples áreas de vidrio esmerilado predominantemente periféricos en todos los lóbulos pulmonares, y numerosos focos de condensación en ambos lóbulos inferiores y escasos en los lóbulos superiores. No se identifican nódulos pulmonares. Bronquiolectasias por tracción y bandas atelectásicas en ambos lóbulos inferiores. Esqueleto torácico sin lesiones de aspecto agresivas.

Impresión:
Examen sin evidencias de tromboembolismo pulmonar. Neumonía multifocal con patrón altamente sugerente de neumonía por COVID-19. Dilatación del tronco la arteria pulmonar. Ateromatosis aórtica.